Tomografía computada de tórax
Hallazgos: Árbol tráqueo-bronquial principal permeable. Grandes vasos mediastínicos de trayecto y calibre normal. Tronco de arteria pulmonar de calibre normal, mide 25 mm. Pulmones bien insuflados, sin imágenes de condensación. Nódulo de 2mm, en el segmento apicoposterior del LSI, sin cambios. Nódulo calcificado de 6mm, en el segmento basal posterior del LID, benigno, sin cambios. Engrosamientos pleurales focales posteriores bilaterales, con calcificaciones lineales a derecha. No se observa derrame pleural. No se observa linfonodos mediastínicos aumentados de tamaño. Corazón de tamaño normal.
Impresión: Nódulo del lóbulo superior izquierdo, de aspecto indeterminado, sin cambios desde 2010. Engrosamiento pleural focal bilateral, de aspecto inespecífico, sin cambios.